TC de tórax

Descripción de hallazgos:
Árbol traqueobronquial principal permeable. Pulmones adecuadamente insuflados. Tenues opacidades en vidrio esmerilado centrolobulillares en el lóbulo inferior derecho, de aspecto inflamatorio. No se observan nódulos sospechosos mayores a 4 mm. Superficies pleurales y pericardio sin alteraciones. Corazón de tamaño normal. Grandes vasos mediastínicos de trayecto y calibre conservados. No se observan linfonodos mediastínicos aumentados de tamaño. Esqueleto torácico sin lesiones traumáticas ni infiltrativas evidentes.

Impresión:
Examen sin hallazgos de significado patológico.